Hallazgos: Tráquea y vía aérea principal permeable. Pulmones bien insuflados, sin identificarse focos de condensación parenquimatosa pulmonar evidente. Disminución de volumen focal en el segmento apical del lóbulo superior derecho asociado a opacidades lineales y nódulos calcificados, de aspecto secuelar. Opacidades lineales en banda en el segmento apical del lóbulo superior izquierdo, de aspecto secuelar. No se identifica derrame pleural ni neumotórax. Foco de ocupación del espacio aéreo en el segmento medial del lóbulo inferior derecho, que mide 15 x 45 mm en sus diámetros principales, de base subpleural amplia asociado a bronquiectasias focales adyacentes. Grandes vasos mediastínicos de configuración habitual. No se identifican linfonodos mediastínicos aumentados de tamaño. Aorta torácica de calibre normal. Incidentalmente, se identifica cálculo de 25 mm en la vesícula biliar. Marcapaso implantado en pared torácica izquierda, cuya sonda ingresa por vena subclavia ipsilateral y el extremo distal se encuentra en ventrículo derecho y en orejuela derecha.
Impresión: Foco de ocupación del espacio aéreo del lóbulo inferior derecho que pudiese corresponder a foco de fibrosis focal o neumonía localizada, menos probablemente una lesión neoplásica. Se sugiere controlar. Colelitiasis.